Antecedentes clínicos:
Neoplasia de ovario en tratamiento. Se compara con tomografía de enero de 2018.

Hallazgos:
Tráquea y bronquios permeables. Pequeño tráqueocele. No se observan focos de condensación. Nódulo en el segmento medial del lóbulo medio sin cambios (imagen 151). No se observa derrame pleural. Vía venosa con extremo en vena cava superior. Aorta torácica y arteria pulmonar de calibre conservado. Corazón de tamaño normal. No se observan adenopatías hiliares o mediastínicas. Estructura ósea sin lesiones destructivas o infiltrativas.

Impresión:
Examen sin hallazgos sugerentes de diseminación en el tórax y sin cambios al comparar con estudio previo.